TC de tórax
Descripción de hallazgos: Vía aérea principal permeable. Signos de lobectomía superior derecha y lobectomía parcial media. Persisten atelectasias en lóbulo medio y lóbulos inferiores, de menor tamaño que en examen previo. Nódulos sólidos pulmonares bilaterales de distribución al azar, que han aumentado en número y tamaño respecto a examen previo, los mayores miden 9 mm y previamente medían 3 - 4 mm. Derrame pleural laminar derecho, de significativa menor cuantía que en estudio previo. Grandes vasos mediastínicos permeables y de calibre normal. Corazón de tamaño normal. No se observa derrame pericárdico. Linfonodos mediastínicos de tamaño normal. Reservorio de quimioterapia subcutáneo pectoral izquierdo con catéter con extremo distal en vena innominada. Esqueleto torácico sin lesiones infiltrativas.
Impresión: Nódulos pulmonares bilaterales de aspecto secundario, de mayor número y tamaño que en examen previo. Leve derrame pleural derecho.